Hallazgos: Examen técnicamente adecuado, con buena opacificación de la arteria pulmonar y sus ramas. No se observan defectos de llene en el árbol arterial pulmonar compatibles con trombos. Tronco de la arteria pulmonar de 24 mm de diámetro. Cámaras cardiacas de tamaño conservado, con relación VD/VI < 1. Grandes vasos mediastínicos sin alteraciones. No se observan linfonodos mediastínicos aumentados de tamaño. Leve derrame pleural bilateral sin cambios significativos con respecto a estudio previo. Pericardio sin alteraciones. Árbol traqueo-bronquial principal permeable. Atelectasias subsegmentarias en ambos lóbulos inferiores. No se observan imágenes de condensación ni nódulos. Cambios postquirúrgicos con artrodesis de columna dorsal con barras de fijación, tornillos y cage intersomático.
Impresión: Examen sin evidencias de tromboembolismo pulmonar. Leve derrame pleural bialateral. Atelectasias subsegmentarias bibasales.